Informe de TC de tórax
Hallazgos: Tráquea y bronquios permeables y de calibre normal. Nódulo de 3 mm en el segmento anterior del lóbulo superior derecho. Nódulo de 3 mm en el segmento posterior del lóbulo inferior izquierdo. No se observan focos de consolidación pulmonar. Superficies pleurales normales. Grandes vasos de configuración normal. La aorta ascendente mide 27 mm y la descendente 25 mm. El tronco de la arteria pulmonar prncipal mide 23 mm. Corazón de tamaño normal. Pericardio sin alteración. Linfonodos mediastínicos normales. No se observan lesiones óseas.
Impresión: Pequeños nódulos pulmonares de naturaleza indeterminada.